INFORME DE TC DE TÓRAX

DESCRIPCIÓN DE HALLAZGOS:
Árbol traqueo-bronquial principal permeable. No se observa focos de condensación. Finas opacidades reticulares periféricas, más evidente en el lóbulo inferior derecho, asociado a leve dilatación de los bronquios segmentarios basales, sin variación respecto estudio previo. Quistes aislados bilaterales, inespecíficos. Nódulo de 3 mm en segmento anterior del lóbulo superior derecho (imagen imagen 79), sin cambios. Superficies pleurales y pericardio sin alteraciones. Corazón de tamaño aumentado a expensas de ambas aurículas. Leve calcificación de arterias coronarias. Grandes vasos mediastínicos de trayecto y calibre normales. Ateromatosis cálcica de la raíz aórtica, arco aórtico y aorta descendente. No se observa adenopatías mediastínicas. Esqueleto torácico sin lesiones infiltrativas.

IMPRESIÓN:
Pequeño nódulo pulmonar derecho de naturaleza indeterminada, sin cambios. Cardiomegalia severa, con dilatación de aurículas.